TOMOGRAFÍA COMPUTADA DE TÓRAX
HALLAZGOS: Tráquea y bronquios permeables, de calibre conservado. Parénquima pulmonar de estructura normal, sin focos de condensación. En el lóbulo medio se observan dos nódulos de 4 y 5 mm de diámetro. Nódulo de 2 - 3 mm en el segmento lateral del lóbulo inferior. Pequeña opacidad nodular de 3 mm en el segmento anterior del lóbulo superior izquierdo. Opacidades lineales de aspecto atelectásico subsegmentario basal posterior bilateral. No se observa derrame pleural. Grandes vasos mediastínicos de trayecto y calibre conservado. Corazón de tamaño normal. Pericardio con leve cantidad de líquido. Linfonodos hiliares y mediastínicos dentro de límites normales. Glándula tiroides aumentada de volumen.
IMPRESIÓN DIAGNÓSTICA: Pequeños nódulos y opacidades nodulares de naturaleza indeterminada. Leve derrame pericárdico. Bocio.